Hallazgos: Vía aérea principal permeable, con algunas secreciones en los bronquios principales. Persiste sin cambios opacidades lineales y reticulares subpleurales bilaterales de predominio basal, asociadas a escasas bronquiolectasias por tracción y tenue vidrio esmerilado. No se observa panalización. También persiste sin cambios un patrón micronodular perilinfático de predominio superior. No se observa focos de condensación ni nódulos sospechosos. No se observa derrame pleural. Superficie pleural lisa. Grandes vasos mediastínicos de calibre conservado. Calcificaciones parietales aórticas. Linfonodos mediastínicos de tamaño normal, parcialmente calcificados. Corazón de tamaño normal, sin derrame pericárdico. Calcificaciones en arterias coronarias. Esqueleto torácico sin lesiones infiltrativas.
Impresión: Hallazgos compatibles con neumoconiosis y elementos de fibrosis pulmonar, estables. Ateromatosis aortocoronaria.